Tomografía computada de tórax

Hallazgos:
Masa hiliar derecha de 3 cm que disminuye el calibre del bronquio fuente y determina disminución de volumen del pulmón ipsilateral. Con atelectasia del lóbulo inferior derecho. Moderado derrame pleural derecho asociado a nodulos pleurales. Leve enfisema paraseptal en ambos campos pulmonares, de predominio en lóbulos superiores. Áreas de vidrio esmerilado en lóbulo superior derecho. Corazón de tamaño normal. No se observa derrame pericárdico. Grandes vasos mediastínicos de trayecto y calibre normales. Escasas placas calcificadas en arco aórtico. Adenopatías paratraqueales derechas de hasta 11 mm de diámetro menor. Esqueleto torácico sin lesiones.

Impresión diagnóstica:
Moderado derrame pleural derecho asociado a lesiones sólidas nodulares subpleurales derechas y masa hiliar ipsilateral , considerar origen neoplásico. Áreas de vidrio esmerilado en lóbulo superior derecho. Leve enfisema pulmonar. Adenopatías mediastínicas.